HALLAZGOS:
Corazón de tamaño normal, con dilatación de la aurícula izquierda. Aorta torácica permeable, presenta los siguientes diámetros (en mm): - Anillo : 26 - Porción sinusal : 32 - Unión sinotubular : 29 - Aorta ascendente : 36 - Arco aórtico : 29 - Porción descendente : 27 Ateromatosis aórtica y de vasos supraáorticos, la de mayor cuantía en el origen de la subclavia izquierda, menor de 50%. Tronco de la arteria pulmonar permeable y de calibre normal, mide 24 mm. Vía aérea principal permeable. Engrosamiento bronquial leve. Secreciones adosadas a la pared de ambos bronquios principales. Enfisema paraseptal y centroacinar leve. No se observan focos de condensación ni nódulos sospechosos. Opacidades en vidrio esmerilado subpleurales posteriores, posiblemente hipoventilatorias. Bandas atelectásicas basales derechas. No se identifica derrame pleural ni pericárdico. No se observan adenopatías ni lesiones óseas de aspecto agresivo. Quistes simples renales derechos de hasta 30 mm, y lesión nodular renal izquierda en el tercio superior de 6 mm, que podría corresponder a un quiste de contenido espeso. Hígado con lesión hipodensa de 12 mm en el segmento VI. Páncreas de forma y tamaño normales, con lesión quística de 8 mm en la cola. Divertículos colónicos, sin signos de complicación.

IMPRESIÓN:
Esclerosis cálcica de la válvula aórtica. Ateromatosis aortocoronaria y de vasos supraaórticos, sin estenosis significativa. Leve dilatación de la aurícula izquierda. Leve enfisema pulmonar. Lesión quística pancreática y pequeño nódulo cortical renal izquierdo, que podrían ser caracterizadas con RM